Tomografía computada de tórax
Descripción de hallazgos: Tráquea y bronquios principales permeables. Engrosamiento de las paredes bronquiales. Grandes vasos mediastínicos de calibre y trayecto normal. Tronco de la arteria pulmonar mide 25 mm. No se observa imágenes de condensación. En este control sólo son visibles algunos pequeños nódulos pulmonares sólidos descritos previamente, de ubicación subpleural en el segmento lingular de 6 mm (imagen 286), yuxtacisural en el segmento lateral del lóbulo medio de 3 mm (imagen 293), subpleural en el segmento posterior del lóbulo inferior izquierdo (imagen 341). Los nódulos de mayor tamaño del segmento medial del lóbulo medio (4 mm), segmento basal anterior del lóbulo inferior derecho de 7 mm y segmento basal anteromedial del lóbulo inferior izquierdo (10 mm), actualmente corresponden sólo a tenues opacidades en vidrio esmerilado. No han aparecido otros nódulos pulmonares. No se observa derrame pleural. Ya no es visible la linfoadenopatía prevertebral derecha de 13 mm, en su lugar se observa un pequeño tejido con densidad partes blandas de 4 mm de espesor. Pequeños linfonodos hiliares derechos y paraesofágicos de hasta 5 mm. Corazón de tamaño normal, sin derrame pericárdico. Tiroides aumentada de tamaño. Hernia hiatal por deslizamiento, sin cambios. Reservorio de quimioterapia pectoral derecho con extremo distal de catéter en vena cava superior.
Impresión: Control de enfermedad metastásica plumonar, con desaparición de los nódulos pulmonares de mayor tamaño y de la adenopatía paravertebral derecha. Bocio. Pequeña hernia hiatal por deslizamiento.